TC de tórax
Hallazgos: Árbol tráqueo bronquial principal permeable. Leve engrosamiento bronquial bilateral. Enfisema para septal en ambos segmentos apicales pulmonares, sin cambios. Nódulo pulmonar en el segmento apical del lóbulo superior derecho de igual tamaño que en control previo. No se observa focos de condensación. No se observa derrame pleural ni neumotórax. Linfonodos mediastínicos de tamaño normal. Corazón de tamaño conservado. Grandes vasos mediastínicos permeables y de calibre conservado.
Impresión: Control Ca testicular derecho en tratamiento, sin signos de implantación secundaria. Pequeño nódulo apical derecho de naturaleza indeterminada sin cambios respecto a examen previo. Enfisema pulmonar.